TOMOGRAFÍA COMPUTADA DE TÓRAX
HALLAZGOS: Tráquea y bronquios fuentes permeables. No se observan focos de condensación. Disminución de volumen de los lóbulos superiores, asociado a bandas parenquimatosas densas, pequeñas calcificaciones y bronquiectasias y bronquiolectasias por tracción, de aspecto cicatricial. Estos cambios se encuentran en menor medida en la língula y en el lóbulo inferior izquierdo. Algunas imágenes de enfisema centrolobulillar bilaterales. Bronquiectasias aisladas en língula y lóbulo inferior derecho. No se observan nódulos pulmonares sospechosos. No se observa derrame pleural. Grandes vasos mediastínicos de calibre conservado, con placas de ateroma parcialmente calcificadas parietales aórticas y en troncos supraaórticos. Corazón de tamaño normal. Extensas calcificaciones en arterias coronarias. Linfonodos supraclaviculares izquierdos, paratraqueales superiores e inferiores derechos, periesofágicos y retrocrurales levemente aumentados de tamaño hasta 14 mm.
IMPRESIÓN: Cambios cicatriciales en los lóbulos superiores, posiblemente secuelas de tuberculosis. Linfonodos mediastínicos bilaterales y supraclaviculares izquierdos levemente aumentados de tamaño. Ateromatosis cálcica aórtica, de troncos supraaórticos y de arterias coronarias.